TC de tórax

Hallazgos:
Árbol traqueo-bronquial principal permeable. Atelectasias subsegmentaria en el segmento lateral del lóbulo medio, en el segmento lingular inferior del lóbulo superior izquierdo y pequeñas atelectasias en el LII. No se observan imágenes de condensación. No se observa nódulos mayores a 4 mm No se observa derrame pleural ni neumotórax Corazón de tamaño normal, pericardio fino. Grandes vasos mediastínicos de trayecto y calibre normal. Tenues placas de ateroma calcificadas en la raíz de la aorta, aorta descendente y vasos supraaórticos. Linfonodos hiliares bilaterales aumentados de tamaño, hasta de 10 mm, y numerosos ganglios visibles en compartimentos mediastínicos paratraqueal superior derecho, subaórtico, subcarinales de tamaño inferior a 10 mm, no confluentes. Esqueleto torácico sin lesiones destructivas. Foco de enostósis en el cuerpo vertebral L2

Impresión:
Pequeñas atelectasias subsegmentarias en los segmentos descritos. Linfonodos mediastínicos e hiliares prominentes, podría ser reactivos. Ateromatosis cálcica aortica y vasos supraaorticos